Informe de TC de tórax

Hallazgos:
Tráquea y bronquios principales permeables. No se observa condensaciones ni nódulos pulmonares sospechosos. Grandes vasos mediastínicos de calibre normal. Arteria subclavia derecha aberrante, como variante anatómica. Placas de ateroma hipodensas en aorta descendente. Corazón de tamaño normal. Pericardio sin alteraciones. Desviación de estructuras mediastínicas hacia la derecha y elevación del hemidiafragma izquierdo, de similar magnitud que estudio previo. No se observa linfonodos mediastínicas mayores a 10 mm de diámetro. Esqueleto torácico sin lesiones traumáticas ni destructivas.

Impresión:
Ascenso diafragmático izquierdo, similar a estudio previo.